Tomografía computada de tórax
Hallazgos: Árbol traqueo-bronquial principal permeable. No se observan focos de condensación ni nódulos sospechosos. Atelectasias subsegmentarias basales izquierdas. Superficies pleurales y pericardio sin alteraciones. Corazón de tamaño conservado. Vasos mediastínicos principales de calibre y trayecto normales. El tronco de la arteria pulmonar mide 25 mm. Mínima ateromatosis cálcica de la raíz aórtica. Algunas placas de ateroma calcificadas en arco aórtico y arterias coronarias. Linfonodos mediastínicos de tamaño conservado. El esqueleto torácico no presenta lesiones de aspecto traumático ni sustitutivo.
Impresión: Ateromatosis cálcica aorto-coronaria, con leve compromiso de la raíz de la aorta.